TC DE TÓRAX
HALLAZGOS: Árbol tráqueo-bronquial principal permeable. Engrosamientos apicales de forma bilateral. Opacidad lineal en el segmento apical del lóbulo superior derecho, asociado a nódulo calcificado de 5 asociado a leve engrosamiento de la pleura en dicho nivel. Tenues imágenes de enfisema. No se identifica nódulos mayores a 3mm en el parénquima pulmonar ni focos de condensación. Atelectasias subsegmentarias basales derechas. Aorta torácica y tronco la arteria pulmonar de calibre conservado. Placas de calcio la pared aórtica y arterias coronarias. Cambios post cirugía de revascularización miocárdica. Corazón con aumento de tamaño del VI, con calcificaciones en su pared que puede corresponder a secuela isquémica. Suturas metálicas de esternotomía, estas últimas bien alineadas hacia la línea media, continuas. No se identifica lesiones óseas traumáticas ni destructivas en el esqueleto óseo torácico. Imagen de aspecto quístico renal derecha, de parcial caracterización en este estudio no dirigido. Ascitis.
IMPRESIÓN: Leve enfisema pulmonar. Opacidades de aspecto residual en el lóbulo superior derecho. Aterosclerosis aórtica y coronaria.